Descripción de hallazgos: Tráquea y bronquios principales permeables. Nódulo pulmonar solido de 8 mm en segmento basal posterior del LII (imagen 296), de bordes lobulados, estable en tamaño respecto estudio previo. No han aparecido nuevos nódulos. No se observan focos de consolidación pulmonar. Opacidades reticulares subpleurales en de predominio basal, asociado a mínimas bronquiolectasias por tracción, alteraciones que persisten en decúbito prono. No se observa panal. Atelectasias subsegmentarias bibasales, mayores a izquierda. Superficie pleural y pericárdica sin alteraciones. Grandes vasos mediastínicos de grosor y trayecto normales. Corazón de tamaño normal. Hipertrofia lipomatosa del septo interauricular. No se observan linfonodos aumentados de tamaño. Cambios degenerativos en columna dorsal. No se observan lesiones infiltrativas evidentes.
Impresión: Nódulo pulmonar izquierdo, estable en tamaño respecto a estudio previo. Signos iniciales de enfermedad pulmonar intersticial difusa, con mínimos elementos de fibrosis. Hipertrofia lipomatosa del septo interauricular.